Tomografía computada de tórax

Antecedentes clínicos: CA de colon. Control. Elevado. Tráquea y bronquios permeables, de calibre conservado. Parénquima pulmonar sin focos de condensación. Nódulo de 2-3 mm en el LID (imagen 75), sin cambios al comparar con estudio previo. Superficies pleurales normales, sin derrame. Corazón y grandes vasos sin cambios. No se observan linfonodos hiliares o mediastínicos aumentado de tamaño. No se identifican lesiones óseas.

Impresión diagnóstica:
Examen sin hallazgos sugerentes de diseminación de su enfermedad en el tórax.